TC de tórax

Hallazgos:
Árbol tráqueo-bronquial principal permeable. No se observa neumomediastino. Grandes vasos mediastínicos de trayecto y calibre normal. Pequeñas condensaciones atelectásicas bibasales. No se observa neumotórax ni derrame pleural. Corazón de tamaño normal. En estudio de ventana ósea no se identifican fracturas.

Impresión:
Condensaciones atelectásicas bibasales.